HALLAZGOS:
Aorta torácica de calibre y trayecto conservados en todos sus segmentos. Medidas de la aorta: Pequeñas calcificaciones en el arco aórtico y en el origen de la arteria subclavia izquierda. Segmento Medida (mm) Anillo valvular aórtico 20 Porción sinusal 25 Unión sino-tubular 18 Aorta ascendente 27 Arco aórtico transverso 22 Arco aórtico distal 22 Istmo 23 Aorta descendente 22 Aorta infradiafragmática 19 No se observan formaciones aneurismáticas, zonas estenóticas, signos de hematoma ni de disección. Tronco de la arteria pulmonar de 26 mm de diámetro, sin defectos luminales sugerentes de trombos en ramas principales ni segmentarias. Corazón de tamaño normal. Linfonodos para cardiacos derechos aumentados de tamaño que en el eje menor miden hasta 12 mm. Linfonodos paratraqueales superiores izquierdos prominentes, miden 8 y 9 mm. No se observa derrame pleural o pericárdico. Árbol traqueo-bronquial principal permeable. Pulmones regularmente insuflados, con opacidades reticulares en segmentos posteriores, dado probablemente por hipoventilación. Enfisema centroacinar leve. No se observan focos de condensación ni nódulos pulmonares mayores de 4 mm. Opacidades con densidad cálcica en el canal medular a nivel de la unión tóracolumbar.

IMPRESIÓN:
Discreta ateromatosis cálcica aórtica. Linfonodos paracardiacos aumentados de tamaño. No se demostró malformación vascular torácica.